Hallazgos:
Artefacto de movimiento respiratorio. Vía área principal permeable. Pequeña imagen nodular parietal en la tráquea superior a derecha, posiblemente corresponda a secreciones. Atelectasia parcial de los lóbulos inferiores. Moderado derrame pleural bilateral, de menor cuantía que en examen previo. Pequeña imagen quística de 5 mm en el segmento basal anterior del lóbulo inferior derecho. No se observa neumotórax. Grandes vasos mediastínicos permeables y de calibre conservado, con placas de ateroma parietales aórticas parcialmente calcificadas y en troncos supraaórticos, destacando placa hipodensa en el origen de la arteria subclavia izquierda. Corazón de tamaño normal. Extensas calcificaciones en arterias coronarias. Leve derrame pericárdico. Linfonodo paracardìaco derecho de 8 mm. Catéter venoso yugular derecho con extremo en vena cava superior. Sonda enteral con extremo infradiafragmático. Pequeño foco esclerótico en el 8º arco costal anterior derecho, inespecífico.

Impresión diagnóstica:
Moderado derrame pleural bilateral, de menor cuantía que en examen previo. Atelectasia parcial de los lóbulos inferiores. Ateromatosis cálcica aórtica, de arterias coronarias y de tronco supraaórticos. Leve derrame pericárdico.